Hallazgos:
Vía aérea principal permeable. No se identifican imágenes de condensación ni nódulos pulmonares de carácter sospechoso. Superficies pleurales y pericardio sin alteraciones. Corazón de tamaño normal. Calcificaciones en arterias coronarias. Grandes vasos mediastínicos de calibre y trayecto normal. Tronco de la arteria pulmonar mide 26 m de diámetro. No se identifican linfonodos mediastínicos aumentados de tamaño. Fractura de arcos costales posteriores del 5to a la 8va costillas derechas, con signos de consolidación en evolución y leve aumento de volumen de las partes blandas adyacentes. No se identifican otras lesiones traumáticas o destructivas en el esqueleto torácico. Pequeña hernia hiatal por deslizamiento. Hernias diafragmáticas posteriores con contenido adiposo.

Impresión:
Fracturas costales derechas de aspecto reciente. Ateromatosis coronaria. Pequeña hernia hiatal.